Antecedentes:
Control nódulo pulmonar.

Descripción de hallazgos:
El nódulo de 6 mm del LID (imagen 99) no presenta cambios al comparar con estudio anterior. La opacidad nodular periférica del LM tampoco presenta variaciones. No se observan focos de condensación. Superficies pleurales normales. Grandes vasos del mediastino y corazón sin cambios. Leve cantidad de líquido pericárdico. No se observan linfonodos hiliares o mediastínicos aumentados de tamaño. No se identifican lesiones óseas.

Impresión:
Nódulo pulmonar derecho sin cambios.